Descripción de hallazgos: Vía aérea central permeable. No se observan focos de condensación. Opacidades reticulares de predominio bibasal, asociadas a leve engrosamiento septal liso, sin panalización. Quiste de 10 mm en el segmento anterior del lóbulo superior derecho. No se observan nódulos de carácter sospechoso. Superficies pleurales y pericardio sin alteraciones. Corazón de tamaño normal. Grandes vasos mediastínicos de calibre normal. Tronco de la arteria pulmonar de 29 mm de diámetro. Placas ateromatosas calcificadas en el arco aórtico. No se observan linfonodos mediastínicos aumentados de tamaño. Aumento del número de linfondos en región axilar bilateral. Esqueleto torácico sin lesiones.
Impresión: Signos de enfermedad pulmonar intersticial de patrón indeterminado. Ateromatosis aórtica. Linfonodos axilares bilaterales.